TC de tórax
Hallazgos: Examen técnicamente adecuado, con buena opacificación de la arteria pulmonar y sus ramas. No se observan defectos de llene en el árbol arterial pulmonar compatibles con trombos. Tronco de la arteria pulmonar de 29 mm de diámetro. Cámaras cardiacas de tamaño conservado, con relación VD/VI < 1. Grandes vasos mediastínicos sin alteraciones. Ateromatosis de la aorta. Linfonodos mediastínicos prominentes. Superficies pleurales y pericardio sin alteraciones. Árbol traquebronquial principal permeable. Pulmones adecuadamente insuflados, sin imágenes de condensación ni nódulos. Esqueleto torácico sin lesiones. Incidentalmente se aprecian tres lesiones redondeadas hipodensas, en el segmento VIII, IVB y la mayor en el segmento VII - VIII de 23 mm. Lesión hipodensa de 117 mm que desplaza la glándula suprarrenal izquierda hacia anteromedial y el bazo hacia anterior, impresiona ubicarse en el polo superior renal.
Impresión: Examen sin evidencias de tromboembolismo pulmonar. Ateromatosis aórtica. Lesiones hipodensas hepáticas y una posiblemente renal izquierdo, inespecíficas.